Tomografía computada de tórax

Hallazgos:
Vía aérea central permeable. Pulmones poco insuflados con opacidades subpleurales por hipoventilación en los lóbulos inferiores que se revirtieron al adquirir en prono. Dos nódulos de 3 mm en el segmento apical del lóbulo superior derecho. No hay áreas de consolidación del parénquima pulmonar. En el mediastino el corazón y los grandes vasos son de calibre y trayecto normal. Aorta y arteria pulmonar permeable, de calibre normal. No hay derrame pleural ni pericárdico. Extensos cambios degenerativos de la columna dorsal, caracterizado por osteofitos marginales, especialmente en el segmento dorsal bajo. Enfisema pulmonar leve.

Impresión diagnóstica:
Pequeños nódulos indeterminados del lóbulo superior derecho. Fenómenos degenerativos de la columna dorsal. Leve enfisema pulmonar.